Descripción de hallazgos:
Árbol traqueo bronquial principal permeable. Pulmones, sin imágenes de condensación ni nódulos sospechosos. Atelectasias subsegmentarias en lóbulos inferiores. Leve derrame pleural bilateral, leve a derecha y moderado a izquierda, con engrosamiento nodular de la pleura bilateral. No se observa derrame pericárdico. Corazón de tamaño normal. Grandes vasos mediastínicos de trayecto y calibre normales. Catéteres venosos derechos derechos con extremo distal en aurícula derecha. No se observa linfonodos mediastínicos aumentados de tamaño. Esqueleto torácico sin lesiones traumáticas ni destructivas. Nódulos tiroideos en el istmo de 10 mm y en el lóbulo izquierdo de 24 mm.

Impresión:
Derrame pleural bilateral, leve a derecha y moderado a izquierda, con engrosamiento nodular bilateral. Nódulos tiroideos.